TC DE TÓRAX

DESCRIPCIÓN DE HALLAZGOS:
Árbol traqueo-bronquial principal permeable. No se observa imágenes de condensación ni nódulos sospechosos. Tenue vidrio esmerilado periférico en el lóbulo medio, inespecífico Superficies pleurales y pericardio sin alteraciones. Corazón de tamaño normal Grandes vasos mediastínicos de trayecto y calibre normales. Ateromatosis aortica y de vasos supraaórticos. Pequeños linfonodos en la cadena mamaria izquierda y paracardiacos derechos de 4 mm. Esqueleto torácico sin lesiones traumáticas ni infiltrativas. Cambios degenerativos de la columna dorsal.

IMPRESIÓN:
Examen sin evidencia de diseminación torácica. Ateromatosis aortica y de vasos supraaórticos.